Informe de TC de tórax

Descripción de hallazgos:
Examen técnicamente adecuado, con buena opacificación de la arteria pulmonar y sus ramas. No se observan defectos de llene en el árbol arterial pulmonar compatibles con trombos. Tronco de la arteria pulmonar de 34 mm de diámetro. Cámaras cardiacas de tamaño conservado, con relación VD/VI < 1. Grandes vasos mediastínicos de trayecto y calibre habitual. Adenopatías del ligamento pulmonar de hasta 13 mm e hiliar izquierda de 14 mm. Superficies pleurales y pericardio sin alteraciones. Árbol traqueo-bronquial principal permeable. Engrosamiento bronquial difuso. Múltiples opacidades nodulillares condensantes bilaterales de distribución peribroncovascular que comprometen en mayor medida el lóbulo medido e inferior derecho, el segmento apicoposterior de lóbulo superior izquierdo y el lóbulo inferior izquierdo. Esqueleto torácico sin lesiones de aspecto agresivo. Esteatosis hepática.

Impresión:
Múltiples opacidades nodulillares condensantes bilaterales, de posible etiología inflamatoria - Infecciosa, con patrón atípico para COVID 19. Adenopatías mediastínicas e hiliar izquierda. Dilatación del tronco de la arteria pulmonar. Esteatosis hepática.